TOMOGRAFÍA COMPUTADA DE TÓRAX
DESCRIPCIÓN DE HALLAZGOS: Pulmones poco insuflados y estudio con artefacto de movimiento respiratorio. Calcificación difusa de la vía aérea y secuela de traqueostomía, sin cambios. Tráquea y bronquio derecho permeables, con escasas secreciones. Obstrucción completa del bronquio izquierdo y sus ramas por contenido hipodenso, determinando atelectasia completa del pulmón izquierdo. Persisten las bronquiectasias cilíndricas de los lóbulos inferiores con ocupación distal y quísticas en el segmento basal posterior del lóbulo inferior derecho. Focos de condensación con densidad de tejido adiposo en lóbulos inferiores, medio y língula, de similar tamaño que en el estudio previo. Han aparecido focos de condensación peribroncovasculares y focos de vidrio esmerilado en lóbulos superior derecho y medio. También ha aparecido derrame pleural bilateral moderado. No se observa linfonodos mayores de 10 mm. Estructuras mediastínicas desplazadas a izquerda. Corazón de tamaño normal. Persiste el derrame pericárdico leve. Aorta de calibre y trayecto normal. Ateromatosis calcificada de aorta y vasos supraaórticos. Pequeño tamaño de la vena yugular interna derecha, puede traducir secuela de trombosis. Leve dilatación de arteria bronquial izquierda. Se ha instalado un catéter venoso central yugular izquierdo con extremo distal en la unión cavoatrial. Sin lesiones óseas de carácter agresivo.
IMPRESIÓN: Atelectasia completa del pulmón izquierdo secundario a obstrucción luminal del bronquio principal izquierdo. Focos de vidrio esmerilado y de condensación en el pulmón derecho, posiblemente de origen inflamatorio infeccioso. Derrame pleural bilateral moderado. Neumonía lipoidea bilateral, sin cambios significativos. Ateromatosis aórtica y de vasos supraaórticos. Bronquiectasias bilaterales.